TC de tórax

Hallazgos:
Árbol tráqueo bronquial principal permeable. Enfisema centrolobulillar y paraseptal de predominio en lóbulos superiores, sin cambios significativos. Bula apical izquierda, de 52 mm en eje cefalo-caudal, sin cambios. No se observan imágenes de condensación ni nódulos sospechosos. Superficies pleurales y pericardio sin alteraciones. No se observan linfonodos mediastínicos aumentados de tamaño. Corazón de tamaño normal. Grandes vasos mediastínicos de calibre y trayecto normales. Esqueleto torácico sin evidencias de lesiones óseas destructivas.

Impresión:
Examen sin evidencias de diseminación intratorácica de primario conocido. Enfisema centrolobulillar y paraseptal de predominio en lóbulos superiores, y bula apical izquierda, sin cambios.